Informe de TC de tórax
Antecedentes clínicos: Neoplasia de ovario.
Hallazgos: Tráquea y bronquios permeables. No se observan focos de condensación o nódulos mayores de 3 mm. No se observa derrame pleural. Aorta torácica y arteria pulmonar de calibre conservado. Corazón de tamaño normal. No se observan adenopatías hiliares o mediastínicas. Linfonodos paracardíacos levemente aumentado de tamaño, de hasta 7 mm. Linfonodos cervicales inferiores y axilares normales. Estructura ósea sin lesiones destructivas o infiltrativas.
Impresión: Examen sin hallazgos sugerentes de diseminación en el tórax. Linfonodos paracardíacos levemente aumentados de tamaño.